TOMOGRAFÍA COMPUTADA DE TÓRAX
HALLAZGOS: Árbol traqueobronquial principal permeable. No se observan focos de condensación. Nódulo sólido de 8 mm en segmento superior del LID (imagen 181) Nódulos sólidos (2) de 4 mm en el segmento posterior y anterior del LSD (imagen 90 y 135) El nódulo subsólido de 6 mm en el segmento lingular inferior (imagen 176). Superficies pleurales y pericardio sin alteraciones. Corazón de tamaño normal. Grandes vasos mediastínicos de trayecto y calibre conservados. No se observan linfonodos mayores a 10 mm. Esqueleto torácico sin evidencia de lesiones de aspecto agresivo. En el abdomen superior no se observan alteraciones.
IMPRESIÓN: Pequeños nódulos pulmonares inespecíficos. Se sugiere control con tomografía en 3 a 6 meses.